Informe de TC de tórax

Hallazgos:
Árbol tráqueo-bronquial principal permeable. Grandes vasos mediastínicos de trayecto y calibre normal. Vena cava superior izquierda persistente drenando hacia la gran vena coronaria. Pulmones bien insuflados, sin sombras de condensación ni nódulos. Línea subpleural bibasal posterior, hallazgo inespecifico. No se observa derrame pleural. No se observa linfonodos mediastínicos de tamaño superior a 10 mm. linfonodo de 9 mm. de diámetro menor en región prevascular alta. Corazón de tamaño normal.

Impresión diagnóstica:
Vena cava superior izquierda persistente.